INFORME DE TC DE TÓRAX
DESCRIPCIÓN DE HALLAZGOS: Vía aérea central principal permeable. Escasa secreciones traqueales. Leve engrosamiento bronquial difuso. Pulmones poco insuflados, con una atenuación inhomogénea del parénquima pulmonar. No identifico imágenes de condensación ni nódulos pulmonares mayores de 5 mm. Tenues opacidades en vidrio esmerilado en el aspecto basal y posterior de los lóbulos inferiores, que disminuyen en adquisición en prono e impresionan ser de origen hipoventilatorio. Aorta torácica de calibre normal. Dilatación del tronco de la arteria pulmonar, que mide 33 mm. Corazón de tamaño normal. Pericardio y superficies pleurales sin alteraciones significativas. Pequeña calcificación pleuroparenquimatosa basal izquierda asociada a una fina banda atelectásica, de aspecto cicatricial. Linfonodos mediastínicos menores de 10 mm. Pequeña adenopatía retroesofágica en ligamento pulmonar de 7 mm, inespecífica. Linfonodo axilar izquierdo parcialmente calcificado Esqueleto torácico sin lesiones agresivas evidentes.
IMPRESIÓN: Discretos cambios inflamatorios de la vía aérea central. Dilatación del tronco de la arteria pulmonar.